Tomografía computada de tórax

Descripción de hallazgos:
Examen limitado por artefacto de movimiento. Árbol tráqueo-bronquial principal permeable. Grandes vasos mediastínicos de trayecto normal. Placas de ateroma calcificadas en aorta y arterias coronarias. Dilatación de la aorta descendente infrerrenal hasta 43 mm. Pulmones hipoinsuflados. Enfisema paraseptal y centrolobulillar en ambos lóbulos superiores. Atelectasia pasiva de segmentos posteriores de los lóbulos inferiores. Extenso enfisema en el plano celular subcutáneo del cuello, pared torácica, pared abdominal, extremidades superiores y mediastino. Neumotórax bilateral mayor a derecha. Leve derrame pleural bilateral. No se observa linfonodos mediastínicos aumentados de tamaño. Corazón aumentado de tamaño normal. Tubos pleurales a derecha con extremo en ápice pleural paramediastínico y a izquierda en la región basal posterior. Catéter venoso yugular derecho con extremo insinuado en tronco venoso braquiocefálico. Suturas metálicas de esternotomía continuas.

Impresión:
Extenso ensfisema subcutáneo y mediastínico, según lo descrito. Neumotórax bilateral. Leve derrame pleural bilateral. Ateromatosis cálcica de ahora y arterias coronarias. Aneurisma de la aorta infrarrenal.